INFORME DE TC DE TÓRAX

HALLAZGOS:
Examen con artefacto de movimiento. Se obtiene adecuada opacificación del árbol arterial pulmonar hasta sus ramas segmentarias, no identificando defectos de llene categóricos compatibles con trombos. Tronco de la arteria pulmonar de calibre normal, mide 25 mm a nivel de la bifurcación. Cámaras cardiacas de tamaño conservado, con relación VD/VI < 1. Grandes vasos mediastínicos de calibre y trayecto normales. No se observan linfonodos mediastínicos mayores de 10mm. Pericardio sin alteraciones. Derrame pleural laminar izquierdo. Árbol traqueo-bronquial principal permeable. Pulmones poco insuflados, sin imágenes de condensación ni nódulos sospechosos. Atelectasias subsegmentarias en ambos lóbulos inferiores, mayores a izquierda. Esqueleto torácico sin lesiones agresivas evidentes.

IMPRESIÓN:
Examen negativo para tromboembolismo pulmonar. Derrame pleural laminar izquierdo.